Descripción de hallazgos:
Examen con artefacto por movimiento lo que degrada la calidad de la de imagen, en estas condiciones: No se observan defectos de llene en el árbol arterial pulmonar compatibles con trombos. Tronco de la arteria pulmonar de 29 mm de diámetro. Cámaras cardiacas de tamaño conservado, con relación VD/VI < 1. No se identifica derrame pericárdico. Calcificaciones coronarias. Grandes vasos mediastínicos de calibre conservado, ateromatosis calcificada aórtica y de vasos supraaórticos. No se observan linfonodos mediastínicos aumentados de tamaño. No se aprecia derrame pleural ni neumotórax. Árbol traqueo-bronquial principal permeable. Áreas de retículo subpleural en áreas declive, probablemente por fenómenos hipoventilatorios. Pulmones sin imágenes de condensación ni nódulos sospechosos. Áreas de mosaico en ambos pulmonares, asociado a leve engrosamiento de las paredes bronquiales. Cambios degenerativos de la columna cervical y dorsal. Secuelas de fracturas en el cuarto, quinto y sexto arcos costales izquierdos en su aspecto lateral.

Impresión diagnóstica:
Examen sin evidencias de tromboembolismo pulmonar. Áreas de mosaico y leve engrosamiento de las paredes bronquiales, puede estar en contexto de enfermedad de vía aérea pequeña. Ateromatosis aórtica y coronaria.